TC DE TÓRAX
DESCRIPCIÓN DE HALLAZGOS: Árbol tráqueo-bronquial principal permeable. No se observan imágenes de condensación ni nódulos sospechosos. Nódulo sólido subpleural basal lateral derecho de 4 mm con aspecto de linfonodo intrapulmonar. Superficies pleurales y pericardio sin alteraciones. Corazón de tamaño normal. Calcificaciones coronarias y en plano valvular aórtico. Grandes vasos mediastínicos de trayecto y calibre normales. Ateromatosis cálcica aórtica y de los vasos supraaórticos. No se observa linfonodos mediastínicos aumentados de tamaño. Numerosas adenopatías axilares y retropectorales, la de mayor tamaño de 32 x 24 mm. También se identifican múltiples adenopatías en los grupos III, IV y V a izquierda, la de mayor tamaño 24 x 13 mm. Esqueleto torácico sin lesiones de carácter agresivo. Pequeña hernia hiatal por deslizamiento.
IMPRESIÓN DIAGNÓSTICA: Múltiples adenopatías axilares, retropectorales y cervicales izquierdas. Ateromatosis aortocoronaria y supraaórtica. Degeneración esclerótica valvular aórtica.